Informe de TC de tórax
Hallazgos: Tubo endotraqueal con su extremo distal insinuado en el bronquio principal derecho. Engrosamiento septal y de insterticio peribroncovascular, asociado a áreas en vidrio esmerilado parchadas, bilaterales, configurando un patrón en empedrado. No se observan imágenes de condensación. Moderado derrame pleural bilateral, que determina atelectasia pasiva parcial de ambos lóbulos inferiores. Grandes vasos mediastínicos de trayecto y calibre conservado. Corazón aumentado de tamaño. Leve derrame pericardico. Ateroesclerosis de la aorta descendente y arco. Linfonodos paratraqueales inferiores derechos y paraaorticos de hasta 9mm. Línea venosa subclavia derecha, con su extremo distal en vena cava superior. Sonda enteral avanzado hasta el fondo gástrico Severa espondilosis dorsal.
Impresión: Signos de edema pulmonar, los focos descritos en lóbulos superiores también podrían ser de origen infeccioso. Moderado derrame pleural bilateral. Atelectasia parcial de ambos lóbulos inferiores.